TC de tórax
Hallazgos: Árbol traqueobronquial principal permeable. Parénquima pulmonar sin imágenes de condensación ni nódulos sospechosos. Superficies pleurales y pericardio sin alteraciones. Corazón de tamaño normal. Grandes vasos mediastínicos de trayecto y calibre normales. Esófago difusamente dilatado, de pared fina, con contenido hidroaéreo, mide hasta 54 mm en el tercio inferior. Cambio de calibre a la altura de esfínter gastroesofágico. No se observa linfonodos mediastínicos aumentados de tamaño. No se aprecia lesiones óseas traumáticas ni destructivas.
Impresión: Dilatación esofágica compatible con acalasia.